Tomografía computada de tórax

Hallazgos:
Examen algo limitado por artefactos de movimiento, especialmente hacia las bases. Árbol traqueo-bronquial principal permeable. Moderado derrame pleural izquierdo, sin loculaciones. No se observa derrame pleural a derecha. Atelectasia pasiva parcial del LII. Atelectasias lineales basales derechas. No se observan focos de condensación ni nódulos sospechosos. Superficies pleurales y pericardio sin alteraciones. Corazón de tamaño normal. Defecto de llene central en la vena yugular derecha, compatible con trombo de aspecto agudo. Vena yugular izquierda permeable. Grandes vasos mediastínicos de trayecto y calibre normales. No se observan linfonodos mediastínicos mayores de 10 mm. Esqueleto torácico sin lesiones traumáticas ni infiltrativas evidentes.

Impresión:
Trombo de aspecto agudo yugular derecho. Derrame pleural moderado izquierdo. Atelectasia pasiva del LII. Atelectasias subsegmentarias derechas.